Hallazgos:
Se observa engrosamiento localizado del pericardio, no calcificado, en relación al surco atrio ventricular izquierdo y pared libre del VI, donde alcanza hasta 6 mm de espesor. En el resto del pericardio se observa espesor normal, menor a 2 mm. El tronco de arteria pulmonar se ve dilatado, mide 39 mm. Disminución brusca de calibre y falta de representación de las ramas segmentarias de arteria para lóbulo inferior derecho, con adecuada permeabilidad del resto de ramas intrapulmonares . Aorta torácica de calibre normal, sin calcificaciones. Corazón aumentado de tamaño, crecimiento de aurícula derecha. Prótesis valvular tricuspídea. Marcapasos ubicado en epigastrio, con electrodos epicárdicos en relación a la aurícula derecha, y tracto de salida del VD. Superficies pleurales normales, sin derrame pleural. Tráquea y bronquios principales permeables, parénquima pulmonar regularmente insuflados, con atelectasias basales, sin alteraciones significativas. Incidentalmente se observan finas colaterales arteriales transpleurales sistémicopulmonares en la base derecha, ramas de arteria frénica derecha. Dilatación de la vena cava inferior y venas hepáticas, moderada.

Impresión diagnóstica:
Engrosamiento localizado no calcificado del pericardio a posterolateral izquierdo, apoya diagnóstico de pericarditis constrictiva. Cardiomegalia con crecimiento de aurícula derecha. Tromboembolismo pulmonar crónico no repermeabilizado de la rama del lóbulo inferior derecho, signos de hipertensión pulmonar.